Hallazgos:
Pulmones hipoinsuflados. Tráquea y bronquios principales permeables. Condensación en ambos lóbulos inferiores subpleural, simétrico, que puede ser de origen atelectásico. No se observan nódulos pulmonares. Grandes vasos de configuración y calibre conservado. Ateromatosis aórtica. Corazón aumentado de tamaño. No se observan linfonodos hiliares o mediastínicos aumentados de tamaño. Sonda enteral avanzada hacia el abdomen.

Impresión diagnóstica:
Condensación de aspecto atelectásico en los lóbulos inferiores.